Hallazgos:
Arbol traqueobronquial principal permeable, con algunas calcificaciones de la pared traqueal y de bronquios principales. Patrón intersticial caracterizado por opacidades reticulares asociada a abundantes quistes confluentes en aéreas de panalización, bronquiectasias y bronquielestasias por tracción, engrosamiento de los septos interlobulillares, de predominio subpleural y basal, formando un gradiente apicobasal. Dilatación del tronco de la arteria pulmonar hasta 35mm. No se observa derrame pleural. Discreto engrosamiento pleural bibasal, sin calcificaciones. Resto de los grandes vasos mediastínicos de trayecto y calibre normal, ateromatosis aórtica leve. Corazón de tamaño normal. Sin derrame pericárdico. Adenopatías mediastínicas paratraqueales , subcarinales, paraaórticas e hiliares bilaterales de hasta 13 mm de diámetro menor, algunas de ellas calcificadas No se identifican lesiones óseas traumáticas ni destructivas, foco de enostosis del cuerpo vertebral de T9 y espondilosis dorsal. Como hallazgo incidental se identifica un cálculo de 2 mm no obstructivo renal derecho.

Impresión:
Signos tomográficos de enfermedad pulmonar intersticial difusa patron UIP. Signos de hipertensión pulmonar. Adenopatías mediastínicas, inespecíficas.